TC de tórax
Descripción de hallazgos: Árbol tráqueo-bronquial principal permeable. No se observa signos de condensación ni nódulos. Superficies pleurales y pericardio sin alteraciones. Corazón de tamaño normal. Prótesis valvular aórtica. Aumento de grosor de las paredes del ventrículo izquierdo. Aumento de calibre de la aorta ascendente que mide hasta 47 mm. Resto de los vasos mediastínicos de calibre y trayecto normal. No se observa linfonodos mediastínicos aumentados de tamaño. No se observa lesiones óseas traumáticas ni destructivas.
Impresión: Dilatación de la aorta ascendente, vista en examen previo, sin cambios Hipertrofia ventricular izquierda, sin cambios.